Hallazgos: Situs solitus bronquial, atrial y abdominal. Mesocardia con dextroapéx. La aorta nace del ventrículo morfológicamente derecho que se ubica a izquierda y la arteria pulmonar nace del ventrículo morfológicamente izquierdo que se ubica a derecha. Aurícula derecha pequeña Arco aórtico a la derecha con nacimiento en espejo de los vasos supra-aórticos. Retornos venosos pulmonares y sistémicos normales. Las medidas de la aorta son las siguientes: - Aorta ascendente: 32 mm. - Aorta ascendente distal: 24 mm. - Cayado aórtico: 21 mm. - Aorta y descendente proximal: 19 mm. - Aorta supra diafragmática 16 mm. - Aorta infra diafragmática 16 mm. - El tronco de la arteria pulmonar principal mide 24 mm, la rama derecha 17 mm y la rama izquierda 29 mm. Cambios quirúrgicos del cierre de la comunicación interventricular. Pericardio normal. No se observan defectos de llene en el territorio vascular pulmonar. Parénquima pulmonar de estructura normal. Superficies pleurales sin alteración. Linfonodos mediastínicos normales.
Impresión: - Situs solitus bronquial, atrial y abdominal. - Mesocardia con dextroapéx. - Transposición de grandes vasos operado. - CIV operada. - Arco aórtico a derecha con nacimiento en espejo de los troncos supra-aórticos.